Descripción de hallazgos:
Artefacto de movimiento. Vía aérea central permeable. Engrosamiento de la pared bronquial y bronquiectasias varicosas y saculares lingulares. Opacidades bibasales, posiblemente hipoventilatorias. Superficies pleurales y pericardio sin alteraciones. Corazón de tamaño normal. Grandes vasos mediastínicos de trayecto y calibre normales. No se observan linfonodos mediastínicos aumentados de tamaño. Esqueleto torácico sin lesiones traumáticas ni infiltrativas evidentes. Hernia de Bochdalek derecha con ascenso de parte del segmento VII hepático y polo superior del riñón derecho.

Impresión diagnóstica:
Enfermedad de la vía aérea con bronquiectasias lingulares. Hernia de Bochdaleck derecha con ascenso de pequeño segmento hepático y renal.